TC DE TÓRAX
HALLAZGOS: Insuflación pulmonar adecuada. Cinco nódulos no mayores de 2 a 3 mm. de diámetro en el segmento anterior del lóbulo superior derecho. Dos nódulos subpleurales de 4 mm y 2 mm . de diámetro en el segmento basal anterior del lóbulo inferior derecho. Nódulo de 2 mm. de diámetro en el segmento ápico posterior del lóbulo superior izquierdo. Nódulo de 2 mm. de diámetro en el segmento lingular superior. Nódulo de 6 mm. de diámetro en el segmento superior del lóbulo inferior izquierdo. Nódulo de 3 mm. de diámetro en el segmento basal antero-medial del lóbulo inferior izquierdo. Nódulo subpleural de 6 mm. de diámetro en el segmento basal lateral del lóbulo inferior izquierdo. Árbol traqueobronquial permeable. No se observa linfondos mediastínicos aumentados de tamaño. Linfonodos paracardiacos de aproximadamente 6 mm de diámetro, Cámaras cardíacas de tamaño normal.
IMPRESIÓN: Pequeños nódulos pulmonares de naturaleza indeterminada en los segmentos mencionados.